Informe de TC de tórax
Descripción de hallazgos: Árbol tráqueo-bronquial principal permeable. Irregularidad del lumen de bronquios segmentarios bilateral, no se demostró bronquiectasias. Opacidades pleuroparenquimatosas de predominio en lóbulos superiores, los que se ven disminuidos de volumen. Líneas parenquimatosas y leve engrosamiento septal en base izquierda, no hay evidencias de panalización. Grandes vasos mediastínicos de trayecto y calibre normal. Nódulo de 5 mm basal lateral izquierdo (img 179). No se observa derrame pleural. Linfonodos mediastínicos aumentados de tamaño parartaqueales, hasta 11 mm. Corazón de tamaño normal. Los cortes abdominales muestran cálculos renales izquierdos.
Impresión: Alteración descrita en lóbulos superiores es sugerente de fibroelastosis pleuropulmonar. Nódulo indeterminado del LII. Litiasis renal izquierda